TC DE TÓRAX

DESCRIPCIÓN DE HALLAZGOS:
Árbol traqueo-bronquial principal permeable. Signos de lobectomía superior izquierda. Clips quirúrgicos en hilio izquierdo. No se observa imágenes de condensación. Nódulo sólido de 4 mm en segmento anterior de lóbulo superior derecho (imagen 167), sin cambios. Nódulo paracisural derecho de 5 mm (imagen 254) , sin variación. No se observa nuevos nódulos. Corazón de tamaño normal. Leve derrame pericárdico, ya descrito en exámenes previos. Grandes vasos mediastínicos de calibre y trayecto normales. No se observa linfonodos mediastínicos aumentados de tamaño. Espondilosis dorsal. Sin lesiones traumáticas ni infiltrativas. Reservorio de quimioterapia sobre el pectoral mayor derecho, con extremo en vena cava superior.

IMPRESIÓN DIAGNÓSTICA:
Pequeños nódulos pulmonares derechos sin cambios.